Tomografía computada de tórax

Descripción de hallazgos:
Examen técnicamente adecuado, con buena opacificación de la arteria pulmonar y sus ramas. Defectos de lleno periféricos y centrales en rama lobar en lóbulo medio y segmentarios basales de ambos lóbulos inferiores, compatible con tromboembolía aguda. Tronco de la arteria pulmonar de 25 mm de diámetro. Resto de los grandes vasos mediastínicos de calibre normal. Cámaras cardiacas de tamaño conservado, con relación VD/VI < 1. No se observan linfonodos mediastínicos aumentados de tamaño. No identifico derrame pleural ni neumotórax. Árbol traqueo-bronquial principal permeable. Atelectasias subsegmentarias basales derechas. Pulmones adecuadamente insuflados, sin imágenes de condensación ni nódulos sospechosos. Esqueleto torácico sin lesiones de aspecto agresivo.

Impresión:
Tromboembolismo pulmonar agudo bilateral y multisegmentario sin signos de sobrecarga ventricular derecha.